TC de tórax

Descripción de hallazgos:
Insuflación pulmonar adecuada. Fina banda atelectásica en el segmento basal posterior del lóbulo inferior izquierdo que puede corresponder a una lesión cicatricial o banda atelectásica. No se observa foco de condensación. El árbol tráqueo bronquial principal se observa permeable. Las estructuras vasculares mediastínicas no presentan alteraciones. Marcapasos bicameral con electrodo en aurícula derecha y ventrículo derecho. Se observa abundante reflujo de medio de contraste hacia el sistema de la vena ácigos. La vena cava superior se observa permeable.